TC de tórax
Hallazgos: Artefacto por movimiento respiratorio. Árbol tráqueo-bronquial principal permeable. No se observa imágenes de condensación ni nódulos sospechosos. Atelectasias bibasales.. No se observa derrame pleural en este estudio. Arteria pulmonar a nivel de la bifurcación de calibre normal, mide 21 mm. Defecto de llene lineal en arteria lobar inferior izquierda, descrito en examen previo. Cámaras cardiacas de tamaño normal, sin desviación de septo y con relación VD/VI menor a 1. Calcificaciones del anillo mitral. Calcificaciones parietales aorticas. Arterias bronquiales superiores prominentes hasta 2 mm. No se observa linfonodos mediastínicos aumentados de tamaño. Tiroides heterogénea, con nódulos bilaterales, algunos calcificados.
Impresión: Atelectasias bibasales. Ateromatosis aórtica.